INFORME DE TC DE TÓRAX
DESCRIPCIÓN DE HALLAZGOS: Vía aérea principal permeable, con algunas secreciones en el lumen de la tráquea y bronquio fuerte izquierdo. No se observan imágenes de condensación ni nódulos sospechosos. Superficies pleurales y pericardio sin alteraciones. Corazón de tamaño normal. Calcificaciones coronarias. Grandes vasos mediastínicos de calibre y trayecto conservado. Placas ateromatosas calcificadas marginales aórticas y en troncos supraaórticos. No se observa linfonodos mediastínicos aumentados de tamaño. Fracturas costales anteriores derechas de aspecto antiguo. No se observan lesiones óseas destructivas.
IMPRESIÓN: Ateromatosis aortocoronaria y de troncos supraaórticos.